Descripción de hallazgos: Árbol tráqueo-bronquial principal permeable. Grandes vasos mediastínicos de calibre normal. Aorta elongada con calcificaciones parietales. Pulmones bien insuflados, sin imágenes de condensación. Bronquiectasias en LSD Nódulo calcificado de 8 mm en segmento apical de LSD. Nódulo de 3 mm en segmento anterior de LID Quiste de 12 mm, en ubicación paracisural de segmento posterior de LSD No se observa derrame pleural. No se observa linfonodos mediastínicos aumentados de tamaño. Linfonodo calcificado de 14 mm. Camaras cardiacas de tamaño normal
Impresión: Bronquiectasias en LSD. Nódulo pulmonar de naturaleza indeterminada.